Informe de TC de tórax

Hallazgos:
Árbol tráqueo bronquial principal permeable. No se observan focos de condensación. Se observa un nódulo calcificado en segmento posterior del lóbulo superior derecho de 6 mm. Nódulo pulmonar no calcificado de 3 mm en el segmento superior del lobulo inferior derecho. Pequeños nódulos centrolobulillares en los lobulos superiores. Enfisema paraseptal en lóbulos superiores y segmentos superiores de lóbulos inferiores de forma bilateral. Adenopatía calcificada de 12 mm en hilio derecho. No se observan otras adenopatías. Corazón de tamaño normal. Se observa aorta torácica con placas de ateromas calcificadas en cayado y aorta descendente.

Impresión:
Enfisema pulmonar bilateral. Nódulo pulmonar calcificado de aspecto benigno Nódulo pulmonar no calcificado de naturaleza indeterminada. Por su tamaño (3 mm) las guias de manejo sugieren control en plazo no menor a un año. Nódulos centrolobulillares, compatibles con bronquiolitis respiratoria del fumador.